Informe de TC de tórax
Hallazgos: Árbol tráqueo-bronquial principal permeable. No observo focos de condensación. Moderado enfisema paraseptal y centroacinar, de predominio en lóbulos superiores. Engrosamiento intersticial intralobulillar periférico de predominio basal, asociado a bronquiolectasias por tracción. No se observa panal. No hay cambios significativos con respecto al estudio previo. Pequeño nódulo pulmonar de 5 mm en el segmento lateral del lóbulo medio (imagen 136), sin cambios con respecto al estudio previo. Corazón levemente aumentado de tamaño. Grandes vasos mediastínicos de calibre y trayecto normales. Placas calcificadas aórticas y de arterias coronarias. Puentes aortocoronarios. No observo derrame pleural ni derrame pericárdico. No observo linfonodos mediastínicos aumentados de tamaño. Elementos de sutura metálicos en el esternón. No observo lesiones óseas torácicas infiltrativas.
Impresión: Moderado enfisema pulmonar y enfermedad pulmonar difusa con elementos de fibrosis, estable. Nódulo pulmonar derecho, estable a más de dos años. Ateromatosis aórtica y de arterias coronarias.